INFORME DE TC DE TÓRAX

HALLAZGOS:
Árbol tráqueo-bronquial principal permeable. Leve engrosamiento de paredes bronquiales en región central. Grandes vasos mediastínicos de trayecto y calibre normal. Pulmones bien insuflados, sin imágenes de condensación. Banda atelectásicas basal derecha. No se observa derrame pleural. No se observa linfonodos mediastínicos aumentados de tamaño. Corazón de tamaño normal. Aorta con algunas calcificaciones parietales. Stent coronario.

IMPRESIÓN:
Leve engrosamiento de pared de bronquios centrales. Bandas atelectásicas. Ateromatosis aórtica.